Hallazgos:
Vía aérea principal permeable. No se observa imágenes de condensación. Fina banda atelectásica del lóbulo inferior derecho. No se observa derrame pleural ni neumotórax. Grandes vasos mediastínicos de trayecto y calibre normales. Corazón de tamaño normal. Adenopatías cervicales izquierdas de hasta 24 mm, sin cambios. Linfonodos periesofágicos y retrocrurales de hasta 15 mm, sin variaciones significativas.

Impresión:
Adenopatías cervicales izquierdas, periesofágicas y retrocrurales sin variaciones significativas.